TC de tórax

Hallazgos:
Árbol traqueo-bronquial principal permeable. Estabilidad de los nódulos pulmonares sólidos bilaterales que se controlan. El de mayor tamaño ubicado en el segmento basal posterior del lóbulo inferior derecho de 13 mm (imagen 213), sin cambios con respecto a estudio previo. No han aparecido nuevos nódulos. No se identifica imágenes de condensación ni neumotórax. Bandas atelectásicas bibasales. Superficies pleurales y pericardio sin alteraciones. Corazón de tamaño normal. Grandes vasos mediastínicos de trayecto y calibre normales. Ateromatosis de vasos supraaórticos, aorta y de arterias coronarias. No se observa linfonodos mediastínicos mayores de 10 mm. Hernia hiatal por deslizamiento y hernia diafragmática posterior derecha con contenido adiposo, sin cambios respecto a estudio previo. Esqueleto torácico sin lesiones traumáticas ni infiltrativas evidentes. Reservorio de quimioterapia en región pectoral derecha, con extremo distal en aurícula derecha, sin cambios. Pequeños nódulos tiroideos hipodensos bilaterales.

Impresión diagnóstica:
Nódulos pulmonares bilaterales, estables. Resto sin cambios.